Tomografía computada de tórax

Hallazgos:
Tráquea y bronquios principales permeables. Se ha retirado el tubo traqueal. Persiste leve engrosamiento bronquial difuso. Han reaparecido extensas opacidades parcheadas y otras nodulares en vidrio esmerilado de distribución peribroncovascular que comprometen todos los lóbulos pulmonares, algunas de ellas más confluentes y con tendencia a la consolidación, en particular en el segmento posterior del lóbulo superior derecho, asociado a leve engrosamiento septal liso de predominio medio - superior. Han desaparecido los opacidades nodulares de los lóbulos inferiores y el foco de condensación del segmento superior del lóbulo inferior derecho a disminuido de tamaño, persistiendo algunas condensaciones peribroncovasculares retráctiles con discretas dilataciones bronquiolares. No se observa derrame pleural. Corazón de tamaño normal. Pericardio fino. Tronco pulmonar mide 33 mm, sin cambios. Aorta torácica de calibre normal, con placas de ateroma calcificadas. Catéter venoso yugular derecho sin cambios posición. Adenopatías mediastínicas sin cambios significativos. Osteoesclerosis difusa sin aparición de lesiones de aspecto agresivo.

Impresión diagnóstica:
Aumento de las opacidades en vidrio esmerilado bilaterales concordantes con nuevo episodio de hemorragia alveolar. Disminución de los signos de inflamación de la vía aérea en lóbulos inferiores y del foco de condensación del LID. Resto sin cambios significativos que consignar.